Informe de TC de tórax
Hallazgos: Árbol traqueo-bronquial principal permeable. No se identifican imágenes de condensación. No se observan nódulos mayores de 4 mm. Superficies pleurales y pericardio sin alteraciones. Corazón de tamaño normal. Grandes vasos mediastínicos de trayecto y calibre normales. No se observan linfonodos mediastínicos aumentados de tamaño. Linfonodo axilar izquierdo calcificado sin cambios. Reservorio de quimioterapia subcutaneo subclavicular izquierdo con catéter central ingresado via subclavia izquierda. Esqueleto torácico sin lesiones de carácter agresivo.
Impresión diagnóstica: Estudio sin evidencias de diseminación secundaria.